TC DE TÓRAX

HALLAZGOS:
Tráquea permeable. Engrosamiento bronquial y bronquiolar de predominio en lóbulos inferiores asociado a tapones mucosos. Nódulo de 3 mm en el LSD (imagen 42). Nódulo de 3 mm en el segmento superior del LID (imagen 89). Nódulo de 2 mm en la língula (imagen 74). Enfisema centrolobulillar. Foco de condensación y atelectasia en el segmento basal posterior del LII. Opacidad nodular de 13 mm en el segmento medial del lóbulo medio. Bandas atelectasicas subsegmentarias bilaterales. Derrame pleural laminar bilateral. Pericardio sin alteraciones. Corazón de tamaño normal. Grandes vasos mediastínicos de trayecto y calibre normales. No se observan linfonodos mediastínicos aumentados de tamaño. Esqueleto torácico sin lesiones traumáticas ni infiltrativas evidentes.

IMPRESIÓN:
Foco de condensación y atelectasia en lóbulo inferior izquierda asociado a signos de enfermedad de la vía aérea que puede corresponder a compromiso inflamatorio-infeccioso. Opacidad nodular en lóbulo medio, inespecífico. Enfisema centrolobulillar. Nódulos pulmonares de naturaleza indeterminada. Derrame pleural laminar bilateral.